Tomografía computada de tórax
Hallazgos: Arbol tráqueo bronquial principal permeable. Nódulo sólido de 18 mm en el segmento ápico-posterior del LSI, de contorno espiculado y otro nódulo sólido de 8 mm en el segmento superior del LII. Ambos nódulos presentan realce tras la administración de contraste. Nódulo de 6 mm en el segmento lateral del lóbulo medio Se identifican además en ambos campos pulmonares, múltiples pequeños nódulos, no mayores a 4 mm. Signos de trombosis crónica, en relación a la vena yugular derecha, comprometiendo el tronco venoso braquiocefálico ipsilateral completamente ocluido. Trombo adherido a la pared de la vena yugular derecha. Corazón de tamaño conservado. El tronco de la arteria pulmonar mide 27 mm y la aorta ascendente mide 34 mm. Presencia de placas ateromatosas a nivel del cayado, vasos supraaórticos, en aorta descendente y a nivel de la arterias coronarias, algunas de ellas calcificadas. No se identifican linfonodos mayores a 10 mm. No se observan lesiones óseas destructivas. Catéter venoso yugular izquierdo con su extremo distal a nivel de la vena cava superior.
Impresión: Nódulos pulmonares en ápice izquierdo que, dado el tiempo de evolución, plantean etiología infecciosa. Ateromatosis aórtica, de vasos supraaórticos y coronarias.